Tomografía computada de tórax

Hallazgos:
Examen limitado por artefactos de movimiento, sin embargo se logra buena opacificación de la arteria pulmonar y sus ramas. No se observan defectos de llene en el árbol arterial pulmonar compatibles con trombos. Tronco de la arteria pulmonar de 27 mm de diámetro. Relación VD/VI < 1. Ambos valores en rango normal. Grandes vasos mediastínicos sin alteraciones. Linfonodos mediastínicos aumentados en número, todos menores de 10 mm. Corazón de tamaño normal. Superficies pleurales y pericardio sin alteraciones. Árbol traqueo-bronquial principal permeable. Se observa tubo endotraqueal con su extremo distal a nivel de la carina, insinuándose en el bronquio fuente derecho. Pulmones adecuadamente insuflados, con focos de condensación en ambas bases pulmonares. Esqueleto torácico sin lesiones. Sonda enteral cursando por el esófago con su extremo distal en estómago.

Impresión:
Examen sin evidencias de tromboembolismo pulmonar. Focos de condensación atelectasicos bibasales.